Informe de TC de tórax
Antecedentes: Daño hepático crónico, hepatocarcinoma. No se cuenta con exámenes previos.
Descripción de hallazgos: Vía aérea principal permeable. No se observa focos de condensación ni nódulos pulmonares. Muy tenue vidrio esmerilado periférico pulmonar bilateral en lóbulos superiores, con algunos micronódulos centrolobulillares, con respeto subpleural, sin bronquiolectasias por tracción ni panal. Trazas de enfisema centrolobulillar. No se observa derrame pleural ni pericárdico. Grandes vasos mediastínicos de calibre normal. Corazón de tamaño normal. Imagen ovalada mediastínica paracardíaca derecha con densidad de agua de aproximadamente 30 x 15 mm, sin alteraciones del tejido circundante, se amolda a las estructuras que contacta, presenta un fino plano de clivaje adiposo con el pericardio. No se observaron adenopatías. Várices periesofágicas. Sin lesiones óseas de carácter destructivo.
Impresión diagnóstica: Lesión quística mediastínica paracardíaca derecha, pudiera corresponder a quiste pericárdico. Tenue compromiso pulmonar periféricono no fibrosante en lóbulos superiores, inespecífico.